HALLAZGOS: Árbol traqueobronquial principal permeable. Retículo de predominio subpleural asociado a bronquiectasias y bronquiolectasias por tracción con tenue vidrio esmerilado en dicha zona, de distribución heterogénea y gradiente ápico basal. Focos incipientes de panalización. No se observan focos de condensación ni nódulos pulmonares de más de 5 mm. Sin derrame pleural. Grandes vasos mediastínicos de calibre habitual. Ateromatosis cálcica de vasos supraaórticos, aorta y arterias coronarias. El tronco de la arteria pulmonar mide 27 mm. Corazón de tamaño normal, leve engrosamiento no calcificados pericárdico sin derrame . No se observan adenopatías mediastínicas. Dilatación difusa esofágica. Múltiples calcificaciones de hasta 5 mm en el tejido glandular mamario denso. Sin lesiones óseas de aspecto agresivo. Calcificaciones en tendón tamaño bilateral, cambio degenerativos articulares glenohumerales. Hernia de la pared abdominal paramediana derecha, con anillo de 11 mm y contenido adiposo. Dilatación de la vía biliar extrahepática de 9 mm, medido en el colédoco suprapancreático, sin factor obstructivo evidente. En el segmento visible la aorta infrarrenal presenta dilatación aneurismática.
IMPRESIÓN: Enfermedad pulmonar difusa con elementos de fibrosis y patrón de probable UIP. Dilatación difusa esofágica. Ateromatosis de vasos supraaórticos, aorta y arterias coronarias. Engrosamiento pericárdico.